TC de tórax
Descripción de hallazgos: Árbol traqueo-bronquial principal permeable. Resolución significativa de los focos de vidrio esmerilado y condensación bilaterales, siendo reemplazados por opacidades reticulares y en banda y tenue vidrio esmerilado de distribución peribroncovascular y subpleural, asociados a imágenes de bronquiectasias y bronquioloectasias por tracción en los lóbulos inferiores y regiones posteriores de los lóbulos superiores. Sólo persisten pequeños focos de condensación subpleurales en el lóbulo superior izquierdo. No se observa nódulos pulmonares. Superficies pleurales y pericardio sin alteraciones. Corazón de tamaño aumentado por leve dilatación ventricular derecha. Grandes vasos mediastínicos permeables, el tronco pulmonar mide 30 mm. No se observan linfonodos mediastínicos ni axilares mayores de 10 mm. Reservorio de quimioterapia en región pectoral derecha con extremo distal del catéter en vena cava superior. Lesiones escleróticas de aspecto no agresivo en el cuarto y noveno arcos costales izquierdos, sin variaciones. Sin lesiones óseas de aspecto infiltrativo.
Impresión: Hallazgos pulmonares bilaterales compatibles con la evolución de una neumonía viral, según antecedentes. Estudio sin evidencia de diseminación torácica. Leve dilatación del VD.